TC de tórax

Antecedentes clínicos:
Cáncer de colon IV en quimioterapia, metástasis hepática operada. Se compara con examen de agosto de 2015.

Descripción de hallazgos:
Vía aérea principal permeable. No se observa focos de condensación. Tenues opacidades nodulares en vidrio esmerilado de hasta 5 mm en el lóbulo medio. Los nódulos pulmonares de lóbulo superior izquierdo han disminuido significativamente de tamaño, midiendo ambos 2 mm (imágenes 30 y 80) (median 4 y 6 mm). No han aparecido nuevos nódulos. Bandas parenquimatosas bibasales de aspecto residual. No se observa derrame pleural. Corazón de tamaño normal. Reservorio de quimioterapia subcutáneo pectoral izquierdo con catéter con extremo distal en vena cava superior. Disminución de calibre del tronco venoso braquiocefálico izquierdo. Restantes vasos mediastínicos permeables y de calibre normal. Linfonodos mediastínicos menores de 10 mm. Hernia diafragmática posterior izquierda con contenido adiposo. Tiroides heterogénea, con áreas nodulares hipodensas en el lóbulo derecho. Esqueleto torácico sin lesiones destructivas.

Impresión:
Significativa disminución de tamaño de los nódulos pulmonares izquierdos. Tenues opacidades en vidrio esmerilado en el lóbulo medio, pudieran ser de origen inflamatorio.